Informe de TC de tórax

Hallazgos:
Tráquea y bronquios principales permeables. Neumotórax moderado bilateral. Tubo de drenaje izquierdo con extremo distal localizado en el aspecto antero-basal del espacio pleural. Tubo de drenaje derecho con extremo distal localizado en el aspecto antero superior del espacio pleural. Aumento de tamaño de la bula apical derecha, ahora mide 39 mm de diámetro. Derrame pleural derecho leve, de leve mayor cuantía. No se observa derrame pericárdico. Corazón de tamaño conservado. Grandes vasos mediastínicos de calibre conservado. Ateromatosis del arco aórtico y coronaria. Catéter epicutáneo derecho con extremo distal en vena cava superior. Enfisema de partes blandas en la pared torácica izquierda, en relación a la inserción del tubo pleural. No se observan linfonodos mediastínicos, hiliares ni axilares aumentados de tamaño. No se identifica neumomediastino. Erosión de las plataformas de los cuerpos vertebrales, inferior de C6 y superior de C7, en relación a espondilodiscitis, sin cambios significativos. No se observan otras lesiones óseas traumáticas ni destructivas. Resto del examen sin unos hallazgos que consignar.

Impresión:
Neumotórax bilateral moderado. Leve aumento de tamaño de la bulla apical derecha. Leve derrame pleural derecho.